DESCRIPCIÓN DE HALLAZGOS: Vía aérea principal permeable, con engrosamiento bronquial difuso. Secreciones traqueo bronquiales. Moderado enfisema paraseptal y centrolobulillar, de predominio en ambos lóbulos superiores, con discreta progresión. Bulas biapicales de hasta 35 mm a derecha. Tenues opacidades reticulares y en vidrio esmerilado, de predominio en los segmentos pulmonares posteriores, inespecíficos. No se observa focos de condensación. Pequeño nódulo sólido de 3 mm en el segmento lateral del lóbulo medio, inespecífico (imagen 146). Pericardio sin alteraciones. No se observa derrame pleural. Corazón de tamaño normal. Grandes vasos mediastínicos de calibre conservado. Placas ateromatosas hipodensas aórticas y en troncos supraaórticos, algunas parcialmente calcificada. La placa más significativa se ubica en el origen de la arteria subclavia izquierda, determinando una estenosis cercana al 50%. No se observan linfonodos mediastínicos aumentados de tamaño. Fracturas antiguas entre el séptimo y noveno arcos costales posteriores derechos.
IMPRESIÓN: Enfisema pulmonar moderado con leve progresión respecto a estudio previo. Ateromatosis aórtica y de vasos supraaórticos. Fracturas costales derechas antiguas.